Informe de TC de tórax
Hallazgos: Árbol traqueo-bronquial principal permeable. Imágenes endoluminales nodulares parcialmente calcificadas en bronquio principal derecho y pared lateral derecha de la tráquea, sin cambios. Bronquiectasias cilíndricas en el lóbulo superior derecho y bronquiolectasias por tracción de predominio en lóbulos inferiores. Mínimo enfisema paraseptal. Opacidades reticulares pulmonares bilaterales y engrosamiento pleural de distribución subpleural con predominio basal y tenue vidrio esmerilado, sin cambios significativos respecto a examen previo. No se observa panal. Pequeñas imágenes nodulares subpleurales y pericisurales, sin cambios. Nódulos pulmonares bilaterales sin cambios significativos. El mayor mide 10 mm (imagen 50), se encuentra en segmento apical del lóbulo superior derecho. No se observa derrame pleural ni pericárdico. Corazón de tamaño normal. Calcificaciones coronarias. Grandes vasos mediastínicos de calibre y trayecto normales. Calcificaciones parietales aórticas. Adenopatías mediastínicas e hiliares sin cambios, miden hasta 12 mm. Esqueleto sin lesiones traumáticas ni infiltrativas evidentes. Reservorio pectoral izquierdo con catéter con extremo distal en vena braquiocefálica izquierda.
Impresión: Nódulos pulmonares bilaterales y adenopatías mediastínicas e hiliares sin cambios significativos. Enfermedad pulmonar intersticial con elementos de fibrosis, sin cambios. Mínimo enfisema pulmonar. Ateromatosis aortocoronaria.